INFORME DE TC DE TÓRAX
DESCRIPCIÓN DE HALLAZGOS: Artefacto de movimiento respiratorio hacia las bases que limita parcialmente el examen. Árbol traqueo-bronquial principal permeable. No se observan focos de condensación. Algunos nódulos pulmonares en vidrio esmerilado bilaterales, los mayores en lóbulo superior derecho de hasta 6 mm, ya presentes en estudio previo, sin cambios de tamaño ni morfología. No han aparecido nuevos nódulos. Leve aumento de las bandas atelectásicas bilaterales. Superficies pleurales sin alteraciones. Cisura accesoria en el LSI. Corazón de tamaño normal. Pericardio fino, sin derrame. Cámaras cardíacas sin trombos evidentes. Trombo tumoral conocido desde la vena renal izquierda y que se extiende hasta la cava supra diafragmática. Aorta tortuosa y elongada, con placas mixtas en el arco aórtico, aorta descendente. Troncos supraaórticos elongados, con placas en tronco braquiocefálico y subclavia izquierda. Linfonodos mediastínicos menores de 10 mm. Resto del estudio sin nuevos hallazgos.
IMPRESIÓN: Nódulos pulmonares en vidrio esmerilado estables. Ateromatosis aórtica y de vasos supraaórticos. Trombo tumoral que se extiende hasta la vena cava inferior, sin cambios.